TC de tórax
Hallazgos: Tráquea y bronquios fuente permeables. Tubo endotraqueal en situación baja, a nivel de la carina. Ocupación por contenido con densidad de partes blandas de los bronquios para los lóbulos inferiores de ambos pulmones. Extensos focos de condensación y atelectasia casi completa de ambos lóbulos inferiores, asociados a imágenes en vidrio esmerilado peribroncovasculares en el lóbulo medio, língula y segmento anterior del lóbulo superior derecho, que pueden tener origen inflamatorio infeccioso. Superficies pleurales y pericardio sin alteraciones. Corazón de tamaño normal. Grandes vasos mediastínicos de trayecto y calibre normales. No se observa linfonodos mediastínicos aumentados de tamaño. Esqueleto torácico sin lesiones destructivas ni infiltrativas evidentes. Sonda enteral avanzada a la cámara gástrica.
Impresión diagnóstica: Ocupación con contenido de densidad de partes blandas de los bronquios para los lóbulos inferiores, asociado a extensos focos de condensación - atelectasia de ambos lóbulos inferiores, hallazgos que sugieren etiología aspirativa. Opacidades en vidrio esmerilado en los segmentos descritos, que puede tener un origen similar. Tubo endotraqueal en situación baja.